TOMOGRAFÍA COMPUTADA DE TÓRAX
HALLAZGOS: Árbol traqueo-bronquial principal permeable. Leve enfisema pulmonar paraseptal y centrolobulillar. Resolución del engrosamiento septal difuso bilateral, persistiendo algunas opacidades en vidrio esmerilado periféricas con mayor compromiso hacia los segmentos basales y posteriores. Nódulos sólidos pulmonares, el mayor de ellos de 8 mm en el lóbulo inferior derecho, todos de similar tamaño que examen previo. Atelectasias subsegmentarias del lóbulo medio y língula. Se ha resuelto el derrame pleural bilateral Corazón de tamaño normal. Pericardio sin alteraciones. Linfonodos mediastínicos menores de 10 mm, ya no se observan las adenopatías descritas en el examen previo. Linfonodos hiliares de hasta 7 mm y cervicales inferiores de 9 mm. no se observa adenopatías axilares. Grandes vasos sin cambios. Como variante anatómica se observa una arteria subclavia derecha aberrante. No observo lesiones óseas de aspecto agresivo. Tiroides aumentada de tamaño.
IMPRESIÓN: Resolución de adenopatías mediastínicas, hiliares, cervicales y axilares descritas en examen previo. Resolución del engrosamiento septal difuso descrito en examen previo. Resto sin cambios.